Tomografía computada de tórax

Hallazgos:
Artefacto de movimiento que limita parcialmente el estudio. Árbol traqueo-bronquial principal permeable. No se identifican focos de condensación. Dos nódulos sólidos de bordes algo irregulares de 6 y 8 mm en el segmento lateral del lóbulo medio y en segmento anterior del lóbulo superior izquierdo respectivamente. Algunos otros pequeños nódulos calcificados, benignos. Superficies pleurales y pericardio sin alteraciones. Corazón de tamaño normal. Grandes vasos mediastínicos trayecto y calibre conservados. Ateromatosis aórtica. No se identifican linfonodos mediastínicos mayores de 10mm. Algunos linfonodos prevasculares y paratraqueales derechos se observan calcificados. Esqueleto óseo torácico sin lesiones óseas de aspecto agresivo.

Impresión diagnóstica:
Nódulos pulmonares, de aspecto sospechoso dado antecedentes de neoplasia. Adenomatosis aórtica.